Informe de TC de tórax

Hallazgos:
Vía aérea principal permeable. No se observa focos de condensación. Pequeño nódulo pulmonar periférico de 3 mm en segmento superior del lóbulo inferior izquierdo. Mínimo enfisema paraseptal en lóbulos superiores. Pequeñas opacidades alargadas subpleurales derechas, de aspecto benigno. Superficies pleurales sin alteraciones. Grandes vasos mediastínicos de calibre normal. Corazón de tamaño normal. Linfonodos mediastínicos e hiliares de tamaño normal. Imagen focal hepática hipodensa de 10 mm, posiblemente quiste.

Impresión diagnóstica:
Mínimo enfisema pulmonar.